TC de tórax

Hallazgos:
Árbol tráqueo-bronquial principal permeable. Tenue opacidad nodular en vidrio esmerilado de 8 mm en el segmento lateral del lóbulo medio (imagen 77). Bandas atelectásicas subsegmentarias de aspecto residual en ambas bases. No se observa imágenes de condensación. Superficies pleurales y pericardio sin alteraciones. Grandes vasos mediastínicos de calibre y trayecto normales. Ateromatosis aórtica. Corazón de tamaño normal. No se observa linfonodos mediastínicos aumentados de tamaño. Esqueleto torácico sin lesiones traumáticas ni destructivas.

Impresión:
Opacidad nodular con atenuación en vidrio esmerilado en el lóbulo medio que podría ser de origen inflamatorio. Sugiere controlar en 3 meses. Ateromatosis aórtica.